HALLAZGOS: Examen técnicamente adecuado, con buena opacificación de la arteria pulmonar y sus ramas.Se identifica un defecto de llene en la rama para el segmento posterio del LSD, compatible con trombo, asociado a imagen sugerente de infarto pulmonar en este mismo segmento. Tronco de la arteria pulmonar de 31 mm de diámetro. En este estudio no dirigido a aorta, sin fase no contrastada inicial, se identifica a nivel de la aorta ascendente una imagen mural semilunar densa , asociado a placas de ateroma parietales que se extienden a la aorta descendente. Derrame pericardico denso, de 24 mm de espesor. No se observan linfonodos mediastínicos aumentados de tamaño. Árbol traqueo-bronquial principal permeable. Opacidades reticulares y en vidrio esmerilado bibasales. Derrame pleural laminar bilateral.
IMPRESIÓN: Signos de tromboembolismo pulmonar de rama para el LSD, asociado a imagen sugerente de infarto pulmonar en este segmento y dilatación del tronco de la arteria pulmonar. Imagen sugerente de hematoma mural de la aorta ascendente, con extensión a la aorta descendente asociado a hemopericardio.